TC DE TÓRAX

DESCRIPCIÓN DE HALLAZGOS:
Árbol traqueobronquial principal permeable. Pulmones sin imágenes de condensación ni nódulos sospechosos. Leve enfisema pulmonar paraseptal y trazas de enfisema centrolobulillar. Superficies pleurales y pericardio sin alteraciones. Corazón de tamaño normal. Grandes vasos mediastínicos de calibre y trayecto normal. No se observa linfonodos aumentados de tamaño. Esqueleto torácico sin lesiones traumáticas ni destructivas. Espondilosis dorsal. Aumento difuso de tamaño de la glándula tiroides.

IMPRESIÓN DIAGNÓSTICA:
Estudio sin evidencia de diseminación torácica de primario conocido. Enfisema pulmonar. Bocio difuso.